Informe de TC de tórax

Hallazgos:
Árbol traqueo-bronquial principal permeable. Escasas opacidades en vidrio esmerilado en el lóbulo superior derecho y en lóbulos inferiores, con distribución periférica. No se observan focos de condensación ni nódulos pulmonares. No se identifica derrame pleural ni neumotórax. Superficies pleurales y pericardio sin alteraciones. Corazón de tamaño normal. Calcificaciones coronarias. Grandes vasos mediastínicos de trayecto y calibre normales. No se observan linfonodos aumentados de tamaño. Esqueleto torácico sin lesiones agresivas.

Impresión:
Escasas opacidades en vidrio esmerilado bilaterales, que, en conjunto al antecedente clínico, son compatibles con neumonía COVID-19, posiblemente en vías de regresión.